Informe de TC de tórax
Hallazgos: Opacidad lineal de aspecto cicatricial en el lóbulo superior derecho. Leve disminución de volumen del lóbulo medio, asociado a dilataciòn bronquial en el segmento lateral. No se observa focos de condensación ni nódulos. Superficies pleurales normales. Vascularización pulmonar sin alteraciones. Grandes vasos de configuración y calibre conservado. Corazón de tamaño normal. No se observan linfonodos hiliares o mediastínicos aumentados de tamaño. Glándulas suprarrenales normales.
Impresión diagnóstica: Cambios cicatriciales en el pulmón derecho. No se observan otros hallazgos.